Informe de TC de tórax

Descripción de hallazgos:
Árbol tráqueo-bronquial principal permeable. Grandes vasos mediastínicos de trayecto y calibre normal. Pulmones bien insuflados, sin imágenes de condensación ni nódulos. No se observa derrame pleural. No se observa linfonodos mediastínicos aumentados de tamaño. Moderado neumomediastino, asociado a enfisema del intersticio pulmonar peribroncovascular y enfisema de las partes blandas del cuello en a región anterior, y posterior izquierda. No identifico el sitio de perforación ni colecciones. Corazón de tamaño normal.

Impresión diagnóstica:
Moderado neumomediastino asociado a enfisema del intersticio pulmonar peribroncovascular y enfisema de las partes blandas del cuello.